Descripción de hallazgos:
Examen técnicamente adecuado, con buena opacificación de la arteria pulmonar y sus ramas. No se observan defectos de llene en el árbol arterial pulmonar compatibles con trombos. Tronco de la arteria pulmonar de 26 mm de diámetro. Cámaras cardiacas aumentadas de tamaño, con relación VD/VI < 1. Pericardio sin alteraciones. Grandes vasos mediastínicos sin alteraciones. Ateromatosis aórtica. Árbol traqueo-bronquial principal permeable. Pulmones hipoinsiflados, sin imágenes de condensación ni nódulos sospechosos. Atelectasias subsegmentarias bibasasles. Superficies pleurales sin alteraciones. No se observan linfonodos mediastínicos aumentados de tamaño. Esqueleto torácico sin lesiones traumáticas ni infiltrativas evidentes. Espondilosis dorsal.

Impresión:
Examen sin evidencias de tromboembolismo pulmonar. Atelectasias subsegmentarias bibasales. Ateromatosis aórtica.